Tomografía computada de tórax
Hallazgos: Árbol tráqueo-bronquial principal permeable. Grandes vasos mediastínicos de trayecto y calibre normal. Pulmones bien insuflados, sin sombras de condensación. Se observan nódulos en los siguientes segmentos: · Apical del LSD: 3 mm, sin cambios · Apico posterior izquierdo: dos nódulos de 4 mm, sin cambios. · Anterior del lobulo superior derecho: 3 mm, sin cambios. · Medial del lobulo medio: actualmente es de morfología triangular y mide 5 mm. No han aparecido nuevos nódulos. Bandas atelectasicas subsegmentarias bibasales. No se observa derrame pleural. No se observa linfonodos mediastínicos aumentados de tamaño. Corazón de tamaño normal.
Impresión: Control de Ca de recto recidivado. Nódulos pulmonares sin cambios respecto a estudio previo del año 2010.